TC de tórax

Hallazgos:
Esófago toracico de calibre normal, leve enngrosamiento de la pared inespecifico en tercio proximal, no hay colecciones periesofagicas ni neumomediastino. Vía aérea principal permeable. No se observan imágenes de condensación. Fenómenos atelectásicos en los lóbulos inferiores. Pequeños nódulos pulmonares de 2 mm a derecha. Leve derrame pleural izquierdo y laminar a derecha. No se observa neumotórax. Aorta permeable y de calibre normal, con placas de ateroma parietales parcialmente calcificadas. Elongación y ateromatosis de troncos supraaórticos. El tronco de la arteria pulmonar mide 30 mm. Corazón de tamaño aumentado. Calcificaciones en arterias coronarias. Stent en CD. Moderado derrame pericárdico. No se observan linfonodos mediastínicos mayores de 10 mm. Catéter venoso yugular derecho con extremo en vena cava superior.

Impresión:
Leve derrame pleural izquierdo y laminar a derecha. Moderado derrame pericárdico. Pequeños nódulos pulmonares derechos de naturaleza indeterminada. Ateromatosis cálcica aórtica, de tronco supraaórticos y de arterias coronarias. Cardiomegalia.